Tomografía computada de tórax
Descripción de hallazgos: Tráquea y bronquios principales permeables. Estructuras vasculares mediastínicas de trayecto y calibre normales. Corazón de tamaño normal. Pericardio fino. No se observa linfonodos mediastínicos aumentados de tamaño. No se observa derrame pleural ni foco de condensación pulmonar. No se observan nódulos pulmonares sospechosos.